Hallazgos:
Se obtiene una adecuada opacificación de la arteria pulmonar y sus ramas principales, no se observan imágenes endoluminales sugerentes de trombosis. Tronco de arteria pulmonar de calibre normal (2,8 cm) Árbol tráqueo-bronquial principal permeable. Grandes vasos mediastínicos de trayecto y calibre normal. Pulmones bien insuflados, sin imágenes de condensación. En el segmento basal lateral derecho se observa un nódulo de 4 mm con densidad de partes blandas, inespecífico. Finas bandas atelectásicas en ambas bases pulmonares que impresionan ser secundarios a fenómenos hipoventilatorios. No se observa derrame pleural. No se observa linfonodos mediastínicos aumentados de tamaño. Corazón aumentado de tamaño. No se observa derrame pericárdico.

Impresión:
Examen negativo para TEP.